TOMOGRAFÍA COMPUTADA DE TÓRAX
HALLAZGOS: Tráquea y árbol bronquial principal de configuración normal. Nódulo calcificado de 2 mm en el lóbulo superior derecho, otro también calcificado de 2 mm en el segmento superior del lóbulo inferior derecho y otro nódulo también calcificado de 2.2 mm en el segmento basal lateral del lóbulo inferior izquierdo. Nódulo sólido, de 7 mm, morfología triangular no calcificado, ubicado en el segmento anterior del lóbulo superior izquierdo. No se observan áreas de condensación ni cavitaciones en parénquima pulmonar. No hay signos de neumotórax ni derrame pleural. Aorta torácica, arteria pulmonar y tronco supraaórticos de configuración normal. No se identifican adenopatías mediastínicas. Corazón de tamaño normal. No se identifica derrame pericárdico. En cortes abdominales bajos se identifica calcificación en el lóbulo hepático izquierdo de 9 mm.
IMPRESIÓN: Nódulo pulmonar del segmento anterior del lóbulo superior izquierdo, de naturaleza indeterminada que se sugiere controlar.